Tomografía computada de tórax
Hallazgos: Árbol traqueo bronquial principal permeable. Pulmones adecuadamente insuflados. No se observan imágenes de condensación. Nódulo sólido ubicado en el lóbulo medio, no presenta cambios con respecto a estudio previo. no se observan otros nódulos sospechosos. Superficies pleurales y pericardio sin alteraciones. Grandes vasos mediastínicos de calibre y trayecto conservado. Reservorio de quimioterapia en tejido subcutáneo de hemitórax derecho en región antero - superior con catéter venoso central subclavio derecho, con extremo distal en tronco braquiocefálico derecho. Tiroides aumentada de tamaño. Persiste sin cambios la lesión esclerótica en relación al pedículo izquierdo de T8.
Impresión diagnóstica: Nódulo pulmonar derecho, sin cambios con respecto a estudio previo.